INFORME DE TC DE TÓRAX

ANTECEDENTES:
Cáncer de endometrio tratado, seguimiento. Se cuenta con exámenes previos, último de enero de 2018.

HALLAZGOS:
Vía aérea principal permeable. No se observa focos de condensación ni nódulos pulmonares mayores de 5 mm. Los pequeños nódulos menores de 3 mm descritos en examen previo no presentan variaciones. No se observa derrame pleural. Superficie pleural lisa. Grandes vasos mediastínicos permeables y de calibre conservado. Corazón de tamaño normal, sin derrame pericárdico. No se observa adenopatías. Pequeño nódulo tiroideo izquierdo de 10 mm. Cambios de aspecto postquirúrgico en el cuerpo vertebral de T11. No se observa lesiones óseas infiltrativas.

IMPRESIÓN DIAGNÓSTICA:
Sin evidencias de diseminación secundaria. Pequeño nódulo tiroideo izquierdo.